Tomografía computada de tórax

Hallazgos:
Árbol traqueo-bronquial principal permeable. Leve dilatación bronquial. Tubo endotraqueal con extremo a 1 cm de la carina. Enfisema paraseptal y centrolobulillar leve. Pulmones poco insuflados. Las opacidades pulmonares han aumentado, con incremento del componente en vidrio esmerilado, especialmente en lóbulos superiores, y condensación atelectásica posterior en lóbulos inferiores, de densidad homogénea, no se evidencia componente necrotizante. Leve derrame pleural bilateral. Corazón de tamaño normal. Pericardio fino. Grandes vasos mediastínicos de trayecto y calibre normales. Vía venosa central yugular derecha con extremo distal en vena braquiocefálica derecha. Vía venosa central subclavia izquierda, con extremo distal en arco de la vena ácigos. Sonda enteral con extremo distal en fondo gástrico. Adenopatías mediastinicas multisegmentarias e hiliares, sin cambios.

Impresión:
Neumonía bilateral, mayor extensión de las opacidades pulmonares. Derrame pleural bilateral leve. Enfisema pulmonar leve.